TOMOGRAFÍA COMPUTADA DE TÓRAX
DESCRIPCIÓN DE HALLAZGOS: Árbol traqueo-bronquial principal permeable. Leve engrosamiento bronquial difuso. Pulmones adecuadamente insuflados, sin imágenes de condensación ni nódulos sospechosos. Pequeño nódulo triangular en relación a la cisura mayor a izquierda de 4 mm (imagen 160), con aspecto de linfonodo intraparenquimatoso. No se observa derrame pleural. Corazón de tamaño normal. Pericardio sin alteraciones. Grandes vasos mediastínicos de calibre normal. Placas ateromatosas parcialmente calcificadas aórticas, destaca placa de superficie irregular en el aspecto superior del cayado aórtico. No se observa linfonodos mediastínicos aumentados de tamaño. Esqueleto torácico sin evidencia de lesiones traumáticas ni destructivas. No se identifica la glándula tiroides.
IMPRESIÓN: Ateromatosis aórtica, con placa de aspecto vulnerable en el cayado.